TC de tórax

Descripción de hallazgos:
Tráquea y bronquios permeables, de calibre conservado. En ambos pulmones se observan múltiples pequeños nódulos principalmente distribuidos en las regiones superiores y medias de los campos pulmonares que se asocian a bandas gruesas de aspecto fibroso, retráctil en los lóbulos superiores y que son compatibles con silicosis complicada. En el lóbulo superior derecho se asocia a leve dilatación bronquial. En el segmento superior del lóbulo inferior izquierdo se observa otra banda densa de morfología irregular que contacta la pared de la aorta descendente. Un bronquio subsegmentario se observa amputado por esta lesión. Mide 4,9 x 2,6 cm en el eje axial, se asocia también a pequeños nódulos adyacentes con uno de mayor tamaño que se ubica en la región hiliar inferior, este último de 15 mm de diámetro, comprimiendo el bronquio del segmento basal lateral del lóbulo inferior izquierdo. En el mediastino se observan adenopatías hiper densas y algunas de ellas parcialmente calcificadas, confluentes, especialmente en la ventana aorto pulmonar y en ambas regiones hiliares, compatible con silicosis. Grandes vasos de trayecto y calibre conservado. Ateroesclerosis aórtica y de arterias coronarias. Corazón de tamaño normal. Pericardio sin alteraciones.

Impresión diagnóstica:
Hallazgos compatibles con silicosis complicada (fibrosis masiva progresiva). No es posible descartar con certeza la posibilidad de lesión neoplásica en el segmento superior del lóbulo inferior izquierdo. Ateroesclerosis aórtica y de arterias coronarias.